Informe de TC de tórax
Hallazgos: Tráquea y bronquios permeables. Signos de enfermedad pulmonar intersticial caracterizado por opacidades lineales de predominio periférico y bronquiolectasias por tracción principalmente en las regiones inferiores. No se observan nódulos ni focos de consolidación pulmonar. Grandes vasos de configuración normal. La aorta ascendente mide 3.4 cm, la aorta descendente 2.3 y la arteria pulmonar principal 2.9 cm. Placas calcificadas en la pared aórtica. Corazón de tamaño normal. Linfonodos mediastínicos levemente aumentados de tamaño, el mayor de ellos de 12 mm, paratraqueal derecho. Aumento de volumen de la mama izquierda y aumento difuso de su densidad, con aspecto de cambios inflamatorios. En la región axilar izquierda se observa una colección de 7.5 x 4.8 x 7.3 cm, en los diámetros transversal, antero posterior y céfalo caudal respectivamente, de pared irregular, de hasta 15 mm de diámetro, captante de contraste endovenoso. Disminución de tamaño del riñón izquierdo. Enfermedad degenerativa de columna dorsal.
Impresión diagnóstica: § Hallazgos inflamatorios en la mama izquierda. § Colección axilar izquierda. § Signos de enfermedad pulmonar intersticial. § Ateromatosis aórtica. § Riñón izquierdo disminuido de tamaño.